Hallazgos:
Árbol traqueo bronquial principal permeable. Pulmones sin imágenes de condensación. Nódulo de 7 mm en la periferia del segmento basal lateral del lóbulo inferior derecho, completamente calcificado, benigno. No se observa nódulos sospechosos. Atelectasias subsegmentarias de lóbulo medio y língula. Superficie pleural y pericárdica sin alteraciones. Corazón de tamaño normal. Grandes vasos mediastínicos de trayecto y calibre normales. Linfonodos mediastínicos de tamaño normal, algunos calcificados. Pequeña hernia diafragmática posterior izquierda, con contenido adiposo. Esqueleto torácico sin lesiones.

Impresión:
Examen sin hallazgos de significado patológico.